Tomografía computada de tórax
Antecedentes clínicos: control post NAC, polimiositis en tto inmunosupresor. Hallazgos Se dispone de examen previo del 20-8-10 para comparar, respecto del cual, ya no es visible la tenue opacidad en vidrio esmerilado previamente descrita en el lóbulo medio. No hay cambios respecto al tamaño y densidad del pequeño nódulo pulmonar estable desde 2008 visible en el segmento anterior del lóbulo superior derecho. El resto del parénquima pulmonar no presenta otros nuevos hallazgos relevantes que consignar. Tráquea y bronquios fuentes de calibre normal, permeables. No se observan linfonodos mediastínicos, hiliares ni axilares aumentados de tamaño. Corazón y grandes vasos de aspecto tomográfico normal. No hay derrame pleural.